TC de tórax

Antecedentes:
Neoplasia en ampolla de Vater operada. Quimioterapia.

Hallazgos:
Tráquea y bronquios permeables. Persisten los nódulos pulmonares pequeños descritos previamente, de hasta 3 mm. No se observan focos de condensación. Superficies pleurales normales. Corazón y grandes vasos sin cambios. Linfonodos hiliares y mediastínicos de tamaño normal. No se observan lesiones óseas sospechosas.

Impresión:
Examen sin cambios al comparar con estudio anterior.